Descripción de hallazgos: Arbol tráqueo bronquial principal permeable. Cambios cicatriciales apicales sin cambios, que impresionan en el contexto del tratamiento del linfoma (radioterapia) Engrosamiento moderado de la vía aérea de los bronquios segmentarios en el lóbulo medio y el lóbulo inferior derecho que no estaba presente en el examen anterior. Además ha aparecido derrame pleural bilateral simétrico, de leve a moderada cuantía, asociado a atelectasia pasiva en segmentos pulmonares inferiores. Corazón de tamaño normal. Pericardio sin alteraciones. Grandes vasos mediastínicos de trayecto y calibre conservado. Tronco de la arteria pulmonar mide 28 mm. y la raíz de la aorta mide 32 mm. Algunas adenopatías pre-vertebrales y subcarinales, sin variaciones. No se identifica lesiones óseas destructivas.
Impresión diagnóstica: Derrame pleural bilateral. Signos inflamatorios de la vía aérea en el pulmón derecho. Cambios de aspecto cicatriciales apical bilateral.